Tomografía computada de tórax

Descripción de hallazgos:
La lesión en el vértice del lóbulo superior derecho impresiona de mismo tamaño, ha disminuido de volumen el lóbulo superior derecho. El nódulo en el lóbulo superior izquierdo mide actualmente 22 mm (media 20). En este control se han hecho más evidentes dos nódulos pleurales en el lóbulo superior izquierdo y en el segmento superior del lóbulo inferior izquierdo de 6 y 11 mm de diámetro respectivamente. La bula del vértice izquierdo actualmente se ve ocupada con liquido. Se observa además algunas densidades en vidrio esmerilado y algunas centro lobulillares en árbol en brote en el lóbulo superior izquierdo y en menor medida en el lóbulo medio. Enfisema paraseptal y centro acinar bilateral de predominio a lóbulos superiores. No se observan signos de derrame pleural ni neumotórax. Linfonodos mediastínicos de tamaño conservado. Corazón de tamaño normal. Grandes vasos mediastínicos permeables, de calibre conservado. Ateromatosis y calcificaciones parietales aórticas. Estenosis de carotida comun izquierda. Derrame pericárdico, sin cambios con respecto a examen previo.

Impresión:
Nódulo pulmonar en lóbulo superior izquierdo con leve aumento de tamaño. Han aparecido dos nódulos pleurales en pulmón izquierdo. Lesión del LSD estable. Atelectasia de lóbulo superior derecho. Pequeñas opacidades en árbol en brote en LSI y LM probablemente de origen infeccioso.